Descripción de hallazgos: Se logra adecuada opacificación de la arteria pulmonar y sus ramas principales, no identificando defectos de llene sugerentes de tromboembolismo pulmonar. Corazón de tamaño conservado, con relación VD / VI menor de 1.Velos valvulares aórticos con calcificaciones. Tronco de la arteria pulmonar de 31 mm. La rama derecha de la arteria pulmonar mide 29 mm y la rama izquierda 26 mm. Vía aérea central principal permeable. Algunas opacidades en vidrio esmerilado de predominio periférico y otras escaass peribroncovasculares perihilares asociados a significativo engrosamiento de los planos cisural y septal liso bilateral, de predominio hacia las bases pulmonares. Moderado derrame pleural bilateral algo mayor a derecha, sin signos de loculación. Imagen quística en la apical derecha, que puede corresponder a dilatación bronquial focal. Pericardio sin derrame significativo. Aorta torácica de calibre normal, con mínimas placas calcificadas en aorta descendente y región sinusal. Algunos linfonodos paratraqueales inferiores bilaterales e hiliares derechos de hasta 12 mm. Esqueleto torácico sin lesiones agresivas evidentes. Cambios degenerativos en columna dorsal.
Impresión: Estudio sin evidencia de tromboembolismo pulmonar. Hallazgos parenquimatosos descritos son más sugerentes de edema pulmonar agudo. Neumonía multifocal por covid 19 parece poco probable. Moderado derrame pleural bilateral. Ateromatosis aórtica . Calcificaciones del plano valvular aórtico. Adenopatías mediastínicas e hiliares, inespecíficas.